Informe de TC de tórax
Descripción de hallazgos: Árbol tráqueo - bronquial principal permeable, con presencia de algunas secreciones en su interior. Las bronquiectasias del segmento apical del lóbulo superior derecho permanecen sin cambios. No observo focos de condensación. Los nódulos pulmonares bilaterales visualizados en los estudios previos permanecen sin variaciones significativas. El nódulo de mayor tamaño se encuentra en el lóbulo superior derecho en su segmento apical, mide 10 mm. Las opacidades reticulares pulmonares bibasales periféricas han aumentado de cuantía respecto a examen previo, se asocia a la presencia de algunas bronquiolectasias por tracción. No se observa panal. El quiste enfisematoso del lóbulo superior derecho permanece sin cambios. No observo engrosamiento ni derrame pleural. Corazón de tamaño normal. No observo engrosamiento ni derrame pericárdico. Grandes vasos mediastínicos de calibre y trayecto normales. Algunas calcificaciones aorto-coronarias parietales. Los linfonodos mediastínicos e hiliares permanecen de similar tamaño. El esqueleto torácico no presenta lesiones traumáticas ni destructivas. Catéter central izquierdo con extremo distal en vena innominada.
Impresión diagnóstica: Leve aumento de la enfermedad pulmonar intersticial con fibrosis. Resto del examen sin cambios significativos.